Tomografía computada de tórax
Hallazgos: Tubo de traqueostomía bien posicionado. Árbol traqueo-bronquial principal permeable. Persisten las condensaciones nodulares bilaterales, de similar tamaño respecto a estudio previo, con algunos que muestran leve mayor cavitación, particularmente en el lóbulo superior derecho. No han aparecido nuevos nódulos pulmonares. También se observa mayor compromiso atelectásico del lóbulo inferior izquierdo, identificando en relación al segmento basal posterior un área central hipodensa, marginada por imágenes de condensación y que muestra menor de realce con el uso de contraste. Leve aumento de componente atelectásico subsegmentario basal derecho. Escaso enfisema pulmonar paraseptal izquierdo, sin cambios. Mínimo derrame pleural izquierdo. Pericardio sin alteraciones. Corazón de tamaño normal, con relación VD/VI menor a 1. En este estudio no dirigido impresiona persistir las imágenes de trombos para los segmentos basales posterior y lateral del lóbulo inferior derecho, agregando una imagen sugerente de trombo de aspecto reciente para el segmento basal posterior del lóbulo inferior izquierdo. No se observan linfonodos mediastínicos aumentados de tamaño. Adenopatías hiliares bilaterales de 11 mm. Resto del estudio sin cambios.
Impresión: Se ha agregado un foco condensación basal izquierdo, que por sus características e imagen sugerente de trombo en segmento basal posterior izquierdo, podría corresponder a un infarto pulmonar. Persisten las imágenes sugerentes de tromboembolismo pulmonar segmentario basal derecho. Estabilidad en número y tamaño, con mayor cavitación de los nódulos pulmonares bilaterales ya conocidos. Adenopatías hiliares bilaterales. Leve derrame pleural izquierdo. Aumento de las atelectasias subsegmentarias basales bilaterales.